TC DE TÓRAX

HALLAZGOS:
Árbol traqueo-bronquial principal permeable. Bronquiectasias cilíndricas en segmento medial de lóbulo medio. Parénquima pulmonar de estructura alterada con extenso vidrio esmerilado que tiende a confluir formando condensaciones de los segmentos basales de ambos lóbulos inferiores asociado a opacidades reticulares bilaterales de predominio periférico y basal y a bronquiectasias por tracción. No se observa panalización. Focos de condensación pulmonar a nivel de ambos lóbulos inferiores. Dos quistes basales derecho.de hasta 7 mm Nódulos de 13 mm, 7 mm , 5 mm y 4 mm en el segmento medial del lóbulo medio. No se identifica derrame pleural ni neumotórax. Vasos mediastinicos de trayecto conservado. La aorta ascendente mide 33 mm y la descendente mide 21mm. Tronco de la arteria pulmonar mide 20 mm. Corazón de tamaño conservado. Se observan escasas placas de ateroma calcificadas en aorta torácica. Pericardio sin alteraciones. Adenopatías paratraqueales inferiores izquierdos de 11 mm, subcarinal de 16 mm, y paraaórtico de 10 mm. Esqueleto torácico sin lesiones.

IMPRESIÓN DIAGNÓSTICA:
Enfermedad pulmonar difusa con posible patrón NSIP. Focos de condensación a nivel de ambos lóbulos inferiores, hallazgos que pueden ser secundarios a reflujo gastoesofágico. Nódulos pulmonares en lóbulo medio, de naturaleza indeterminada. Bronquiectasias en lóbulo medio. Adenopatías mediastínicas. Ateromatosis aórtica.